Hallazgos:
Tráquea y bronquios principales permeables, de calibre normal. Múltiples focos en vidrio esmerilado y de relleno alveolar bilaterales, de predominio periférico y en lóbulo inferior derecho. Sin nódulos, derrame pleural ni neumotórax. No se observa linfonodos mediastínicos mayores de 10 mm. Corazón de tamaño normal. Sin derrame pericárdico. Grandes vasos mediastínicos de trayecto y calibre normal. Esqueleto torácico sin lesiones infiltrativas ni traumáticas evidentes. Hernia hiatal paraesofágica. Cambios de gastrectomía parcial.

Impresión:
Hallazgos altamente sugerentes de neumonía por covid.